Tomografía computada de tórax

Hallazgos:
Tráquea y bronquios principales permeables. Pulmones adecuadamente insuflados, sin imágenes de condensación pulmonar. Grandes vasos mediastínicos de calibre y trayecto conservado. No se identifican linfonodos mediastínicos ni hiliares aumentados de tamaño. Corazón de tamaño normal. Pericardio sin alteraciones. Superficies pleurales sin alteraciones. No se identifica derrame pleural ni neumotórax. Marcada escoliosis dorsal de convexidad derecha.

Impresión:
Examen sin evidencias de derrame pleural. Escoliosis dorsal.